DESCRIPCIÓN DE HALLAZGOS:
Árbol traqueo-bronquial principal permeable, con algunas secreciones traqueales. Atelectasia de los segmentos basales posterior y lateral del lóbulo inferior derecho. Moderado derrame pleural y laminar izquierdo. No se identifica nódulos sospechosos. Banda atelectásica basal posterior izquierda. Pequeño quiste pulmonar enfisematoso en el lóbulo superior izquierdo. El tronco de la arteria pulmonar mide 30 mm. Múltiples adenopatías cervicales inferiores y axilares bilaterales, paratraqueales superiores e inferiores, subcarinales, hiliares bilaterales, paracardíacas y retrocrurales, de hasta 24 mm en las regiones axilares. Corazón de tamaño normal. No se identifica lesiones óseas traumáticas ni destructivas en el tórax. Calcificación lineal vesicular, que puede corresponder a cálculo o a vesícula en porcelana. Hepatoesplenomegalia. Líquido peritoneal laminar perihepático. Adenopatías retroperitoneales y en el ligamento gastrohepático. Signos de edema de las partes blandas de la pared toracoabdominal a nivel dorsolumbar.

IMPRESIÓN:
Atelectasia basal derecha. Moderado derrame pleural y laminar izquierdo. Compromiso adenopático cervical inferior, mediastínico, axilar y abdominal en contexto de síndrome linfoproliferativo. Hepatoesplenomegalia. Mínima ascitis.